INFORME DE TC DE TÓRAX

HALLAZGOS:
Aorta torácica de trayecto conservado en todos sus segmentos, presenta dilatación de su porción ascendente hasta 40 mm. Extensa ateromatosis parcialmente calcificada que compromete todos los segmentos de la arteria, las placas tienen un grosor de hasta 5 mm, que no producen obstrucción significativa, con irregularidad de la superficie de las placas hipodensas de la aorta descendente. Ateromatosis en el origen de los vasos supraaórticos, que no produce estenosis significativa. Nacimiento común del tronco braquiocefálico derecho con la carótida izquierda, como variante anatómica. Arterias subclavias permeables, elongadas. Medidas de la aorta: Segmento Medida (mm) Anillo valvular aórtico 31 X 23 Porción sinusal 37 X 38 x 36 Unión sino-tubular 35 X 33 Aorta ascendente proximal 40 X 38 Aorta ascendente distal 36 X 35 Arco aórtico transverso 34 X 32 Istmo 31 x 30 Aorta descendente 31 x 30 Tronco de la arteria pulmonar de 27 mm de diámetro. Corazón con leve dilatación del VI y aumento de grosor de sus paredes hasta 11 mm. Extensa ateromatosis calcificada en arterias coronarias. Linfonodos mediastínicos de tamaño normal. Superficies pleurales y pericardio sin alteraciones. Árbol traqueo-bronquial principal permeable. Pulmones sin imágenes de condensación ni nódulos sospechosos. Esqueleto torácico sin lesiones infiltrativas. secuelas de fracturas costales anteriores bilaterales.

IMPRESIÓN:
Extensa ateromatosis de la aorta, según lo descrito. Leve dilatación de la aorta ascendente. Ateromatosis de arterias coronarias. Hipertrofia y dilatación ventricular izquierda.